Tomografía computada de tórax

Hallazgos:
Árbol traqueobronquial principal permeable. Retículo de predominio sub pleural y distribución heterogénea, con gradiente ápico basal, asociado a bronquiectasias y bronquiolectasias por tracción y focos de panalización en ambas bases pulmonares. Septos interlobulillares engrosados asociado a opacidades nodulares en vidrio esmerilado bilaterales distribuidas en forma difusa y aumento de grosor del intersticio axial. Sin derrame pleural. Aorta de calibre conservado. Ateromatosis cálcica de vasos supraaórticos, aorta y arterias coronarias. El tronco de la arteria pulmonar mide 37 mm. Crecimiento auricular izquierdo. Calcificación de anillo valvular mitral. Derrame pericárdico laminar Adenopatía paratraqueal inferior derecha de 17 mm y paracardíaca derecha de 6 mm. Dilatación difusa esofágica. Sin lesiones óseas de aspecto agresivo.

Impresión:
Enfermedad pulmonar difusa con elementos de fibrosis y patrón consistente con UIP. Opacidades nodulares en vidrio esmerilado bilaterales, posiblemente por congestión considerando la presencia de signos de edema del intersticio axial y periférico.. Signos de hipertensión pulmonar. Adenopatía mediastínica y paracardíaca.